TC DE TÓRAX
DESCRIPCIÓN DE HALLAZGOS: Árbol tráqueo bronquial principal permeable. Pulmones sin imágenes de condensación ni nódulos pulmonares sospechosos. Superficies pleurales sin alteraciones. No se observa derrame pleural. Pericardio fino. Corazón de tamaño normal. Grandes vasos mediastínicos de trayecto y calibre conservados. Como variante anatómica se observa menor desarrollo de la arteria vertebral derecha. No se observa linfonodos mediastínicos aumentados de tamaño. Esqueleto torácico sin lesiones traumáticas ni destructivas. Reservorio de quimioterapia en pared torácica izquierda, con extremo distal en vena cava superior.
IMPRESIÓN DIAGNÓSTICA: Examen sin evidencia de diseminación secundaria de primario conocido.